TOMOGRAFÍA COMPUTADA DE TÓRAX
HALLAZGOS: Arbol tráqueo bronquial permeable. No se observa condensación. Opacidades centrolobulillares con aspecto de árbol en brote, en segmento lingular y superior del lóbulo inferior izquierdo. Nódulo de aspecto sólido calcificado de 3 mm en el segmento superior del LID. No se observa derrame pleural. Leve dilatacion de la aorta ascendente. Algunas calcificaciones parietales aórticas. Corazón de tamaño normal. Periardio sin alteraciones. No se observa linfonodos mediastinicos aumentados de tamaño. Catéter venoso central con extremo dista en vena cava superior.
IMPRESIÓN: Sin evidencias de diseminación intratorácica de su enfermedad de base. Signos sugerente de bronquiolitis infecciosa en lingula y lobulo inferior izquierdo.